Informe de TC de tórax

Descripción de hallazgos:
Vía aérea principal permeable. No se observa focos de condensación ni nódulos pulmonares sospechosos. Pequeño nódulo poligonal paracisural izquierdo de 5 mm, con aspecto de linfonodo intrapulmonar. No se observa derrame pleural. Grandes vasos del mediastino de calibre normal. Placas de ateroma parcialmente calcificadas en aorta descendente. Defectos de lleno hipodensos en ramas arteriales pulmonares para los segmentos anterior de lóbulo superior derecho, lateral del lóbulo medio, basales posterior y lateral del lóbulo inferior derecho y subsegmentarios en língula y lóbulos inferiores compatibles con trombos, en este estudio no angiográfico. Corazón de tamaño normal, sin derrame pericárdico. Linfonodos mediastínicos de tamaño normal. No se observa adenopatías hiliares ni axilares. Imágenes densas escleróticas en arcos costales derechos, inespecíficas, pudiera corresponder a focos de enostosis. Secuelas de fracturas costales derechas. Numerosas pequeñas lesiones osteolíticas de distribución difusa en el esqueleto torácico.

Impresión:
Hallazgos compatibles con tromboembolismo pulmonar bilateral, sin signos de sobrecarga ventricular derecha. Alteración difusa a nivel de la densidad ósea, con pequeñas imágenes osteolíticas, que pudieran ser de origen secundario. Ateromatosis aórtica.